Tomografía computada de tórax
Hallazgos: Árbol traqueobronquial principal permeable. No se observan imágenes de condensación. Nódulo sólido de 5 mm en segmento apical del lóbulo superior derecho (imagen 34). Atelectasias subsegmentarias en el segmento basal posterior en ambos lóbulos inferiores. Superficies pleurales sin alteraciones. No se observa derrame pleural. Corazón de tamaño normal. No se identifica derrame pericárdico. Grandes vasos mediastínicos de calibre y trayecto normales. Ateromatosis aórtica y de vasos supraaórticos. No se identifican linfonodos mediastínicos ni hiliares aumentadas de tamaño. Esqueleto torácico sin lesiones de aspecto agresivo. Acuñamiento anterior del cuerpo vertebral de 11. Nódulo tiroideo derecho de 4 mm.
Impresión diagnóstica: Pequeño nodulo solido de naturaleza indeterminada en el LSD. Ateromatosis aortica leve Pequeño nodulo tiroideo.